TC de tórax
Descripción de hallazgos: Árbol Traqueo-bronquial principal permeable. Algunas secreciones hipodensas traqueales. No se observan imágenes de condensación, ni focos contusos pulmonares. No se observan nódulos pulmonares mayores de 5 mm. Pericardio sin alteraciones. No se observa derrame pleural. Grandes vasos mediastínicos de calibre conservado. Corazón de tamaño normal. No se observan adenopatías mediastínicas. Esqueleto torácico sin lesiones infiltrativas ni destructivas evidentes.
Impresión: Examen sin hallazgos patológicos significativos.